Informe de TC de tórax
Hallazgos: Árbol traqueo-bronquial principal permeable. Patrón de atenuación en mosaico asociado a leve engrosamiento difuso de la pared bronquial. Enfisema paraseptal difuso de predominio superior, asociado a opacidades reticulares subpleurales difusas. Quistes aéreos pulmonares y bronquiolectasias en región postero basal de ambos campos pulmonares. Hallazgos sin cambios significativos respecto a estudio previo. Engrosamiento del espacio extrapleural en región anterior izquierda, de atenuación grasa. No se observan imágenes de condensación ni nódulos. No se observa derrame pleural. Pericardio sin alteraciones. Corazón de tamaño normal. Ateromatosis cálcica coronaria. Aumento del calibre del tronco de la arteria pulmonar, mide 34 mm. Resto de grandes vasos mediastínicos de trayecto y calibre normal. Ateromatosis cálcica aórtica y de vasos supraaórticos. Se observan linfonodos paratraqueales superiores e inferiores, paraaórticos e infracarinales, de tamaño menor a 10 mm. Focos escleróticos en el aspecto póstero-lateral del séptimo arco costal izquierdo, en el ángulo inferior de la escápula izquierda y en varios cuerpos vertebrales dorsales, estables respecto a estudio previo. Cambios degenerativos de la columna dorsal. Fractura antigua del manubrio esternal. Nódulos tiroideos derechos, el mayor de 20 mm, sin cambios. Cambios postquirúrgicos en pared torácica anterior izquierda.
Impresión diagnóstica: Focos escleróticos óseos sugerentes de implantes secundarios, sin cambios. Enfisema pulmonar y enfermedad pulmonar intersticial, con algunos hallazgos iniciales de fibrosis, estable respecto a estudio previo. Aumento del calibre del tronco de la arteria pulmonar, sugerente de hipertensión pulmonar. Ateromatosis aortocoronaria. Nódulos tiroideos.